Tomografía computada de tórax

Hallazgos:
Tráquea y bronquios principales permeables. Compromiso pulmonar difuso caracterizado por áreas de relleno alveolar, bronquiectasias y bronquioloectasias por tracción, quistes de distribución tanto subpleural como peribronquial , algunas áreas parcheadas de aumento de la atenuación en vidrio esmerilado y otras áreas lobulares hiperlúcidas probablemente reflejando atrapamiento aéreo, estas alteraciones se distribuyen en forma parcheada, con compromiso extenso del lóbulo superior derecho y ambos lóbulos inferiores especialmente izquierdo. No observo zonas de panalización. No hay derrame pleural ni derrame pericárdico. Aorta torácica de calibre normal con calcificaciones parietales en el arco y segmento descendente. Calcificaciones coronarias. Corazón de tamaño normal. Mínimo engrosamiento pericárdico. Adenopatías mediastínicas paratraqueales, prevasculares, y en la región aortopulmonar, no confluentes con diámetros de hasta 15 mm. Las imágenes del abdomen superior muestran nódulos corticales renales que probablemente corresponden a quistes, uno de ellos hiperdenso en el polo superior del riñón izquierdo.

Impresión diagnóstica:
Enfermedad pulmonar difusa, con abundante fibrosis, que por su patrón plantea neumonitis por hipersensibilidad entre las posibilidades diagnósticas. Ateromatosis aortocoronaria. Quistes renales.